DESCRIPCIÓN DE HALLAZGOS:
Tráquea y bronquios permeables, de calibre conservado. Los nódulos pulmonares de 4 y 5 mm. ubicados en el segmento superior y basal lateral del lóbulo inferior derecho no presentan cambios. Se ha hecho visible un nódulo en el segmento ápico posterior del lóbulo superior izquierdo de 5 mm. que no estaba presente en estudio anterior. Opacidad en vidrio esmerilado en el lóbulo inferior izquierdo, inespecífica. No se observa derrame pleural. Grandes vasos de trayecto y calibre conservado. Corazón de tamaño normal. Pericardio sin alteraciones. Linfonodos hiliares y mediastínicos normales.

IMPRESIÓN DIAGNÓSTICA:
Aparición de un nódulo pulmonar en el lóbulo superior izquierdo. Nódulos pulmonares derechos estables.